TC de tórax

Hallazgos:
Árbol tráqueo-bronquial principal permeable. Similar distribución de los micronódulos perilinfáticos bilaterales, con predominio en lóbulos superiores, algunos conglomerados que forman nódulos de mayor tamaño y de morfología irregular. Nódulo solido de 6 mm en el segmento apicoposterior, que puede corresponder a una confluencia de micronódulos, sin cambios. Persiste sin variación significativa el engrosamiento septal y las atelectasias bibasales. Resolución del derrame pleural bilateral. Corazón de tamaño normal. No se observa derrame pericárdico. Las adenopatías paratraqueal inferiores, hiliares bilaterales y paraesofágicas presentan similares características. Significativas disminución de tamaño de las adenopatías axilares bilaterales, particularmente a izquierda, donde ya no se observa la gran masa axilar. En su lugar, en este control se aprecian imágenes nodulares residuales - adenopatías de hasta 26 mm y una pequeña colección líquida de 18 mm en el plano celular subcutáneo, esta última que ha disminuido significativamente de tamaño. Persisten las imágenes de estenosis focal en arterias para el lóbulo medio y para el lóbulo inferior derecho y sus ramas segmentarias proximales, asociando la presencia de adenopatías hiliares e interlobares adyacentes. En el hilio izquierdo también se observan adenopatías. Múltiples placas ateromatosas aórticas. Esqueleto torácico sin lesiones agresivas ni traumáticas. Resto del estudio sin cambios.

Impresión:
Ya no se observa la gran masa axilar izquierda, persistiendo algunas imágenes nodulares -adenopatías residuales y una pequeña colección líquida, esta última de menor tamaño. Disminución de las adenopatías axilares bilaterales. Múltiples adenopatías mediastínicas y paraesofágicas estables. Estenosis de arterias pulmonares lobares derechas sin cambios, posiblemente en contexto de mediastinitis fibrosante. Patrón micronodular perilinfático algunos con tendencia a confluir en nódulos, hallazgos compatibles con silicosis complicada con fibrosis masiva progresiva inicial. Resolución del derrame pleural bilateral. Ateromatosis aórtica.